Informe de TC de tórax

Hallazgos:
Examen técnicamente adecuado, con buena opacificación de la arteria pulmonar y sus ramas. No se observan defectos de llene en el árbol arterial pulmonar compatible con trombos. Tronco arteria pulmonar mide 23 mm de diámetro. Cámaras cardíacas de tamaño conservado, con relación VD/VI menor a 1. Calcificaciones coronarias. No se observa derrame pericárdico. Grandes vasos mediastínicos de calibre normal, extensas calcificaciones parietales aórticas y en troncos supraaórticos. Tráquea y bronquios principales permeables. Engrosamiento difuso de las paredes bronquiales, con impactaciones mucosas de la vía aérea distal hacia las bases. Ha disminuido de tamaño el componente de vidrio esmerilado del área de condensación descrita del segmento anterior del lóbulo superior derecho, actualmente mide 9 mm. La otra área de condensación nodular descrita en segmento apicoposterior de lóbulo superior izquierdo no presenta cambios. Los nódulos descritos previamente, no presenta cambios. Persiste sin cambios los focos alveolares periféricos en ambos lóbulos inferiores. Enfisema centrolobulillar destructivo avanzado y paraseptal leve, sin cambios. No se identifican linfonodos mediastínicos aumentado de tamaño. Leve derrame pleural bilateral, mayor izquierda, sin cambios. Esqueleto torácico sin lesiones óseas de aspecto agresivo. Persisten sin cambios el acuñamiento de cuerpos vertebrales dorsales y las secuelas de fractura del esternón y costillas bilaterales.

Impresión:
Examen sin evidencia de tromboembolismo pulmonar. Estabilidad de los focos de condensación en lóbulos inferiores. Nódulos pulmonares de naturaleza indeterminada, sin cambios. Resto del estudio sin variaciones significativas que consignar.